Tomografía computada de tórax

Hallazgos:
Árbol traqueobronquial principal permeable. Grandes vasos mediastínicos de trayecto y calibre normal. Cambios actínicos a nivel del segmento apicoposterior del lóbulo superior izquierdo. Foco de condensación en el lóbulo superior izquierdo, con compromiso predominante de la língula. Pequeña opacidad subpleural en vidrio esmerilado de 7 mm en el segmento lateral del lóbulo medio de aspecto benigno. Enfisema centrolobulillar bilateral, de predominio en lóbulos superiores. Leve a moderado derrame pleural bilateral. Linfonodos paratraqueales superiores derechos discretamente aumentados de tamaño. Linfonodos aortopulmonares calcificados. Corazón de tamaño normal. Ateromatosis aórtica y de arterias coronarias.

Impresión diagnóstica:
Imágenes de relleno alveolar en la língula de probable origen infeccioso. Enfisema pulmonar. Derrame pleural bilateral.